Hallazgos:
Árbol tráqueo-bronquial principal permeable. Grandes vasos mediastínicos de trayecto y calibre normal. Pulmones bien insuflados, sin imágenes de condensación. Pequeños nódulos pulmonares sin cambios. Se observan atelectasias segmentarias en lóbulo medio e inferior derecho y segmento posterior del lóbulo inferior izquierdo, sin cambios No se observa derrame pleural. No se observa linfonodos mediastínicos aumentados de tamaño. Corazón de tamaño normal. Prótesis valvular mitral. Cerclaje de alambre esternal. Aplastamientos vertebrales dorsales sin cambios.

Impresión:
Atelectasias bibasales. Valvulopatia mitral operada.